Informe de TC de tórax
Hallazgos: Arbol tráqueo bronquial principal permeable. En el segmento anterior del lóbulo superior derecho se ve una cavidad de paredes finas, con un nivel hidroaéreo en su interior, la cual mide 7.3 x 5.5 cm. y presenta amplitud contacto en la superficie pleural. En su aspecto posterior y superior hay una estructura tubular que impresiona corresponder a un bronquio en su interior. Nódulo pulmonar del lóbulo inferior izquierdo calcificado, de 3 mm. En el mediastino no se visualiza adenopatías. La arteria pulmonar de calibre normal. La aorta presenta abundantes calcificaciones y placas no calcificadas en toda su extensión. Calcificaciones en el plano de la válvula aórtica y en el anillo mitral polo inferior. Corazón globalmente aumentado de tamaño. Pericardio fino. En la pared torácica superior izquierda se observa un área calcificada, del tejido celular subcutáneo ¿secuela quirúrgica?.
Impresión: Imagen de paredes finas y con contenido hidroaéreo en lóbulo superior derecho compatible con bula sobre infectada. Hay una imagen que puede corresponder a una comunicación bronquial en su aspecto superior y posterior. Significativa ateromatosis de la aorta torácica. Cardiomegalia.